HALLAZGOS: Tráquea y bronquios principales permeables. No se observan imágenes de condensación. Nódulo sólido de 7 mm en el segmento basal anteromedial del lóbulo inferior izquierdo (imagen 265), sin cambios. Ya no está presente el nódulo irregular del lóbulo inferior izquierdo. Nódulo sólido de 3 mm paracisural en lóbulo medio, con el aspecto de un linfonodo intrapulmonar. No han aparecido nuevos nódulos pulmonares sospechosos. Superficies pleurales y pericardio sin alteraciones. No se identifica linfonodos mediastínicos mayores de 10 mm. Linfonodos paratraqueales superiores derechos de hasta 8 mm, sin cambios. Corazón de tamaño normal. Calcificaciones de vasos coronarios. Grandes vasos mediastínicos de trayecto y calibre conservados. Placas ateromatosas hipodensas en aorta, algunas parcialmente calcificadas. Placas cálcicas en vasos supraaórticos. Esqueleto torácico sin lesiones infiltrativas. Cambios degenerativos dorsales. Nódulo tiroideo derecho de 14 mm, sin cambios. Granulomas calcificados en bazo.
IMPRESIÓN: Nódulo sólido pulmonar izquierdo, estable. Ateromatosis aortocoronaria vasos supraaórticos. Nódulo tiroideo derecho.